Tomografía computada de tórax
Hallazgos: Tráquea y bronquios principales permeables. No se identifican imágenes de condensación ni nódulos pulmonares de aspecto sospechoso. Superficies pleurales y pericardio sin alteraciones. Grandes vasos mediastínicos de calibre y trayecto conservados. Corazón de tamaño normal. No se observan linfonodos mediastínicos ni axilares aumentados de tamaño. Esqueleto torácico sin lesiones traumáticas ni infiltrativas evidentes. Tampoco identifico lesiones evidentes en pared torácica anterior por este método de estudio. Aumento volumen de la glándula tiroides a expensas del lóbulo izquierdo, que presenta imágenes nodulares hipoecogénicas y otras más heterogéneas de hasta 15 mm, con extensión al mediastino superior.
Impresión: Bocio multinodular con extensión intratorácica. Se sugiere evaluar con ecografía.